Informe de TC de tórax

Hallazgos:
Vía aérea principal permeable. Algunas bronquiectasias cilíndricas bibasales. Impactaciones mucosas en la vía aérea distal. Pequeñas densidades centrolobulillares periféricas en el lóbulo superior derecho, también impresionan en relación con la vía aérea pequeña. Engrosamiento pleuropulmonar retráctil en lóbulos superiores, de predominio posterior, con presencia de algunas calcificaciones y bronquiectasias. No se observa focos de condensación ni nódulos pulmonares de morfología sospechosa. Patrón de atenuación en mosaico pulmonar bilateral, de predominio medio y superior, con menor calibre de las estructuras vasculares en las áreas hipodensas. Tenue vidrio esmerilado difuso en los lóbulos inferiores y algunos septos gruesos. Adenopatía paratraqueal inferior derecha de 10 mm. Grandes vasos mediastinicos de trayecto y calibre normal. Ateromatosis cálcica del arco aórtico, aorta descendente y tronco arterial braquicefálico. Corazón de tamaño normal. Pequeñas calcificaciones en arterias coronarias. Pequeña hernia hiatal por deslizamiento. Nódulo hipodenso renal exofítico derecho de aspecto quístico. No se observa lesiones óseas de aspecto agresivo.

Impresión:
Cambios de aspecto secuelar tuberculoso pleuropulmonares apicales. Signos de bronquiolitis constrictiva. Algunas bronquiectasias bilaterales. Vidrio esmerilado bibasal, inespecífico, puede ser de origen inflamatorio o corresponder a enfermedad pulmonar difusa. Ateromatosis aortocoronaria. Adenopatía mediastínica derecha. Pequeña hernia hiatal.